INFORME DE TC DE TÓRAX
HALLAZGOS: Tronco de arteria pulmonar de calibre normal, mide hasta 21 mm Defecto de llene en la arteria interlobar derecha, que se extiende hasta las ramas para los segmentos basal posterior y basal lateral. Defecto de llene en la rama de la arteria pulmonar para el segmento basal posterior izquierdo. Aorta de trayecto y calibre normales Cavidades cardíacas de tamaño normal. No hay signos de sobrecarga de cavidades derechas. No observo linfonodos mediastínicos aumentados de tamaño. Tráquea y bronquios principales permeables. Parénquima pulmonar de adecuada transparencia No se observa condensaciones
IMPRESIÓN DIAGNÓSTICA: Hallazgos compatibles con Tromboembolismo pulmonar de rama interlobar derecha y segmentarias basales bilaterales según lo descrito. Se avisa a medico tratante